Hallazgos. Adecuado contraste de la arteria pulmonar y sus ramas, no se identifica defectos de llene sugerentes de trombos. Tronco de la arteria pulmonar de calibre normal, sin embargo, la rama pulmonar principal izquierda es de mayor tamaño de lo habitual. Corazón de tamaño conservado. No se observa derrame pericárdico. Aorta torácica permeable de calibre normal. No se observa adenopatías. No se observa derrame pleural. Vía aérea principal permeable. No se observa focos de condensación ni nódulos de morfología sospechosa. Esqueleto torácico sin lesiones traumáticas ni destructivas. Imágenes hipodensas múltiples en el hígado de aspecto quístico, la mayor en el domo de aproximadamente 33 mm.
IMPRESIÓN DIAGNÓSTICA: Sin evidencias de tromboembolismo pulmonar.